Tomografía computada de tórax
Hallazgos: Árbol tráqueo bronquial principal permeable. Grandes vasos mediastínicos de calibre y trayecto normal. Ateromatosis de arco aórtico. Pulmones bien insuflados, sin focos de condensación. Pequeños nódulos pulmonares sin cambios respecto a examen previo. Banda atelectásica basal derecha. No se observan derrame pleural ni neumotórax. Linfonodos mediastínicos de tamaño normal. Corazón de tamaño normal. No se visualiza derrame pericárdico. Nódulos tiroideos. Área delimitada por borde esclerótico de 2,1 cm ubicada en la cabeza humeral izquierda, de aspecto no agresivo
Impresión diagnóstica: Nódulos pulmonares sin cambios significativos respecto a examen previo. Nódulos tiroideos. Área de borde esclerótico de aspecto no agresivo en la cabeza humeral izquierda, sin cambios respecto examen previo.